TC de tórax

Hallazgos:
Árbol traqueobronquial principal permeable. Pulmones adecuadamente insuflados. No se observan focos de condensación. No se observan nódulos sospechosos. Pequeña opacidad nodular del segmento posterior del lóbulo superior derecho sin variaciones. Enfisema centrolobulillar moderado y paraseptal leve, que predomina en los lóbulos superiores. Superficies pleurales y pericardio sin alteraciones. No se observa derrame pericárdico. Grandes vasos mediastínicos de trayecto y calibre conservados. Placas de ateroma calcificadas de la aorta. Llinfonodos hiliares y mediastínicos de tamaño normal. Pequeña linfonodos izquierdo prominente, sin variaciones. Esqueleto torácico sin lesiones traumáticas ni destructivas.

Impresión:
Sin evidencia de diseminación torácica Enfisema pulmonar.